Informe de TC de tórax
Antecedentes clínicos: SDRA vs NAVM. Obstrucción intestinal. Se compara con tomografía del 04.07.2016.
Hallazgos: Árbol tráqueo-bronquial principal permeable, con imágenes de secreciones en tráquea y bronquio izquierdo. Tubo endrotraqueal con extremo distal a 21 mm de la carina. Persisten los focos de relleno alveolar y vidrio esmerilado ya descritos, aunque de menor cuantía actualmente, siendo más confluentes en LSD y LM. Han disminuido los signos de edema intersticial, con mínimo engrosamiento septal. Atelectasia de los segmentos basales del LID y LII. Derrame pleural derecho moderado, de mayor cuantía e izquierdo laminar, de menor cuantía, no tabicados. Catéter tipo pigtail en la región basal anterior del espacio pleural izquierdo. Corazón de tamaño normal. Pericardio sin alteraciones. Grandes vasos mediastínicos de trayecto y calibre normal. Calcificaciones aorto-coronarias. No se observa linfonodos mediastínicos aumentados de tamaño. Catéter yugular derecho, con extremo distal en vena cava superior. Catéteres subclavios izquierdo y derecho, con extremos distales en vena cava superior. Sonda enteral avanzada hasta estómago. Estructura ósea sin lesiones destructivas o infiltrativas.
Impresión diagnóstica: Focos de condensación de predominio en lóbulo superior derecho, de leve menor cuantía. Derrame pleural moderado a derecha y laminar izquierdo. Han disminuido los signos de edema intersticial. Resto sin cambios significativos.